Descripción de hallazgos:
Árbol traqueo-bronquial principal permeable. Pulmones adecuadamente insuflados, sin imágenes de condensación ni nódulos. Superficies pleurales y pericardio sin alteraciones. Corazón de tamaño normal. Grandes vasos mediastínicos de trayecto y calibre normales. No se observan linfonodos mediastínicos aumentados de tamaño. Esqueleto torácico sin lesiones. Remanente tímico en mediastino anterior, sin cambios respecto a examen previo. Catéter venoso con extremo distal en vena cava superior.

Impresión diagnóstica:
Examen sin evidencias de diseminación de su patología de base. Bocio difuso.